INFORME DE TC DE TÓRAX

HALLAZGOS:
Se observa extenso derrame pleural derecho, con un colapso subtotal del pulmón ipsi lateral, asociado a un engrosamiento pleural nodular irregular de la región apical, tercio medio del hemitorax y que impresiona comprometer el aspecto posterior de la pleural mediastínica de hasta 10 mm de grosor, de aspecto neoplásico Desplazamiento moderado hacia la izquierda de las estructuras mediastínicas. No se observa broncograma aéreo en el pulmón colapsado. Los bronquios no son evaluables a este nivel. No hay evidentes lesiones endobronquiales. Pulmón izquierdo sin imágenes de condensación ni nódulos. Atelectasia subsegmentaria basal derecha. Leve derrame pericárdico. Corazón de tamaño normal. Grandes vasos mediastínicos de calibre conservado, con leve disminución del calibre de la vena cava y ácigos secundaria a comprensión por el derrame. Placas ateromatosas calcificadas marginales de pared aórtica y arteria coronaria izquierda. Adenopatías paracardíaca, de la cadena mamaria derecha y para aórticas, de hasta 10 mm. Adenopatías parietales derechas. Esqueleto torácico sin lesiones traumáticas ni infiltrativas evidentes. No se observa lóbulo tiroideo izquierdo.

IMPRESIÓN:
Extenso derrame pleural del hemitórax derecho asociado a engrosamiento pleural de aspecto neoplásico, y que desplaza las estructuras mediastínicas hacia la izquierda. Atelectasia subtotal del pulmón derecho. Ateromatosis aórtica y de arterias coronarias.